Tomografía computada de tórax

Descripción de hallazgos:
Arbol traqueobronquial principal permeable. Pulmones bien insuflados, no se observan imágenes compatibles con condensaciones. Múltiples nódulos pulmonares bilaterales, sin crecimiento significativo con respecto al examen previo. A modo de ejemplo el nódulo mayor ubicado en el segmento basal anterior del lóbulo derecho, mide 11 mm (en examen previo 11 mm), y el otro nódulo en la misma localización actualmente mide 9 mm (8 mm en examen previo). No se observan nuevas lesiones nodulares. Contornos pleurales y pericárdicos de aspecto normal. No se observa derrame pleural ni pericárdico. Grandes vasos mediastínicos de calibre normal, la aorta ascendente mide 26 mm, y el tronco y la arteria pulmonar 19 mm. Algunas placas de ateroma calcificadas parietales aórticas. Corazón de tamaño normal. Linfonodos mediastínicos de tamaño conservado. Catéter de reservorio de quimioterapia en región torácica anterior derecha, con su extremo distal en aurícula derecha. Nódulo tiroideo hipodenso en el lóbulo izquierdo, sin cambios con respecto a examen previo. Persisten pequeñas lesiones escleróticas nodulares en el manubrio esternal y en el cuerpo de T10, sin cambios significativos con respecto a examen previo.

Impresión diagnóstica:
Control de Ca de colon con metástasis pulmonares, sin cambios significativos con respecto a examen previo. Ateromatosis aórtica. Nódulo tiroideo izquierdo, estable.